TC de tórax
Hallazgos: Árbol tráqueo-bronquial principal permeable. Grandes vasos mediastínicos de trayecto y calibre normal. Calcificaciones parietales de la aorta y coronaria izquierda. Pulmones bien insuflados, sin imágenes de condensación. Atelectasias basales subsegmentarias en los segmentos basales posterior y laterales del LID. Atelectasia lineal en el segmento superior del LII. Imágenes quísticas enfisematosas apicales derechas. Nódulo subpleural ubicado en el segmento basal posterior del LII, de 3 mm. Nódulo subpleural calcificado de aspecto benigno, ubicado en el segmento basal posterior del LID, de 7 mm. No se observa derrame pleural. No se observa linfonodos mediastínicos aumentados de tamaño. Corazón de tamaño normal. Tiroides con gruesas clacificaciones
Impresión: Atelectasias subsegmentarias en el lóbulo inferior derecho.y lineal en el LII. Quistes enfisematosos apicales derechos. Pequeño nódulo pulmonar izquierdo de naturaleza indeterminada. Ateromatosis calcica de la aorta y coronaria izquierda.